Tomografía computada de tórax

Hallazgos:
Árbol tráqueo bronquial principal permeable. No observo focos de condensación ni nódulos pulmonares. Superficies pleurales y pericardio sin alteraciones. Grandes vasos mediastínicos de calibre y trayecto normal. El tronco de la arteria pulmonar mide 22 mm. No observo linfonodos mediastínicos mayores a 10 mm. Esqueleto torácico sin lesiones traumáticas ni destructivas. Reservorio de quimioterapia pectoral derecho, con el extremo distal de catéter en vena cava superior. La Presencia de tejido tímico en mediastino anterior, posiblemente por hiperplasia. Glándula tiroides heterogénea.

Impresión diagnóstica:
Examen sin evidencias de diseminación torácica.